Hallazgos: Árbol traqueo-bronquial principal permeable. Persisten el extenso retículo subpleural asociado a algunas áreas de opacidad en vidrio esmerilado y bronquiectasias por tracción, que muestran gradiente apicodorsal determinando mayor compromiso en bases pulmonares. Comparativamente con estudio del 2017 se observa progresión. También se observa mayor panalización. Se han agregado focos de condensación bilateral y aumento de la densidad parenquimatosa de predominio peribroncovascular en ambos campos pulmonares, comprometiendo principalmente el lóbulo superior derecho, lóbulo medio, língula y ambos lóbulos inferiores. No se identifica nódulos sospechosos en estas condiciones. No se aprecia derrame pleural ni pericárdico. Corazón de tamaño aumentado en forma global, Calcificaciones en arterias coronarias. Grandes vasos mediastínicos de trayecto y calibre normales. Tronco de la arteria pulmonar de 29 mm. Placas de ateroma calcificadas y elongación de la aorta torácica y en troncos supraaórticos, Adenopatías paratraqueales bilaterales, las mayores a derecha de hasta 17 mm, hiliares bilaterales de hasta 14 mm, subcarinal de 15 mm, en su mayoría de mayor tamaño respecto a estudio previo. Cambios degenerativos de la columna torácica y glenohumerales a derecha, sin cambios significativos. No se observa lesiones óseas traumáticas ni destructivas. La lesión quística multitabicada de la cola pancreática ya conocida, impresiona de mayor tamaño, midiendo actualmente de 9,8 x 9,4 cm en sus ejes axiales mayores. Lesión hepática de aspecto quístico en el segmento IV de 15 mm, sin cambios significativos.
Impresión: Enfermedad pulmonar intersticial fibrosante consistente con patrón UIP, con signos de progresión respecto a estudio previo. Focos de condensación bilaterales de distribución peribroncovascular posiblemente por sobreinfección agregada.. Adenopatías mediastínicas e hiliares bilaterales, de mayor tamaño respecto a estudio previo. Cardiomegalia. Ateromatosis aortocoronaria y de vasos supraaórticos. Aumento de tamaño de lesión quística multitabicada pancreática ya conocida. Resto del estudio sin cambios significativos.